TC de tórax
Hallazgos: Artefacto de movimiento respiratorio, lo que degrada la calidad de la imagen. Vía aérea principal permeable, con engrosamiento bilateral de las paredes bronquiales y algunas secreciones en el lumen de la tráquea y bronquio fuente izquierdo y fenómenos de impactación mucosa de la vía aérea distal. Opacidades parenquimatosas en los lóbulos inferiores, mayores a izquierda, posiblemente atelectásicas. Extenso enfisema centrolobulillar y paraseptal pulmonar bilateral. No se observa nódulos mayores de 4 mm. No se observa derrame pleural ni neumotórax. Pequeño foco de engrosamiento pleural nodular en el lóbulo superior izquierdo, inespecífico. Grandes vasos mediastínicos de trayecto normal, con placas de ateroma calcificadas parietales aórticas y en troncos supraaórticos. Aumento de calibre del tronco de la arteria pulmonar, mide 32 mm. Corazón de tamaño normal, con extensas calcificaciones en arterias coronarias. Linfonodos mediastínicos de tamaño normal. Nódulo hipodenso suprarrenal derecho de aproximadamente 30 mm.
Impresión diagnóstica: Signos inflamatorios bronquiales. Enfisema pulmonar. Aumento de calibre de la arteria pulmonar. Opacidades pulmonares bibasales posiblemente atelectásicas. Extensa ateromatosis cálcica de aorta, troncos supraaórticos y de arterias coronarias. Nódulo suprarrenal derecho de naturaleza indeterminada.